Antecedente: Cáncer lingual. Elevado. Traquea y bronquios permeables. Secreciones en la tráquea. Enfisema pulmonar centrolobulillar y paraseptal mayor de los lóbulos superiores. No se observan focos de condensación o nódulos sospechosos. Superficies pleurales normales. Grandes vasos del mediastino de trayecto y calibre normal. Placas de calcio a la pared aórtica, troncos supraaórticos y arterias coronarias. Corazón de tamaño normal. No se observan adenopatías hiliares o mediastínicas. No se observan lesiones óseas.
Impresión diagnóstica: Examen sin hallazgos sugerentes de diseminación de su enfermedad en el tórax.